Tomografía computada de tórax

Hallazgos:
Tráquea y bronquios principales permeables y de calibre normal. Pequeños granulomas calcificados en el parénquima pulmonar, sin significado patológico. En las regiones posteriores del lóbulo inferior derecho se observa algunas opacidades lineales subpleurales de aspecto residual. No se observan focos de condensación. Superficies pleurales normales. Grandes vasos de calibre y configuración normal a. Ateromatosis aórtica y de arterias coronarias Corazón de tamaño normal. No se observan linfonodos hiliares o mediastínicos aumentados de tamaño. Pequeña hernia hiatal por deslizamiento.

Impresión diagnóstica:
Examen sin hallazgos sugerentes de diseminación secundaria intratorácica. Ateromatosis aórtica y de arterias coronarias.